Informe de TC de tórax

Hallazgos:
Tráquea y árbol bronquial principal permeable. Bronquiectasias a nivel del lóbulo inferior izquierdo. No se observan focos de condensación ni nódulos pulmonares. Pleura sin alteraciones. Corazón de tamaño normal. No se observa derrame pericárdico. Grandes vasos mediastínicos de trayecto y calibre normal. El tronco de la arteria pulmonar mide 22 mm. Ateromatosis calcificada del arco aórtico. Linfonodos mediastínicos de tamaño normal, sin cambios respecto a estudio previo. Tiroides de tamaño aumentado, con gran nódulo heterogéneo del lóbulo izquierdo, con extensión intratorácica. Esófago sin alteraciones. Incurvación escoliótica de convexidad derecha. Leve espondilosis dorsal. No se observan lesiones óseas de aspecto agresivo. Pared torácica sin alteraciones.

Impresión:
Examen sin hallazgos de diseminación torácica. Bronquiectasias en el lóbulo inferior izquierdo. Ateromatosis aórtica. Bocio nodular intratorácico.